Hallazgos: Tráquea y bronquios principales permeables. En el lóbulo medio se observa un nódulo con densidad en vidrio esmerilado de 7 mm. de diámetro. Nódulo de 5 mm. en el segmento superior del lóbulo inferior izquierdo, también con densidad en vidrio esmerilado. No se observan focos de condensación ni signos de enfermedad intersticial. Ateromatosis aórtica y de arterias coronarias. Corazón de tamaño normal. No se observan linfonodos hiliares o mediastínicos aumentados de tamaño. El lóbulo tiroídeo derecho se encuentra reemplazado por la presencia de un nódulo de 4.5 x 3.3 x 2.7 cm. en los diámetros céfalo caudal, transversal y antero-posterior respectivamente, de estructura heterogénea luego del uso de contraste endovenoso. El lóbulo tiroídeo izquierdo y el istmo son de tamaño normal. No se observan adenopatías cervicales. Glándulas submaxilar y parótidas normales. Incidentalmente se observa estenosis significativa en el origen de la carótida interna derecha, lo que se sugiere evaluar dirigidamente.
Impresión diagnóstica: Bocio secundario a nódulo tiroídeo derecho. Nódulos pulmonares en “vidrio esmerilado”, de aspecto tomográfico indeterminado. Se sugieren controlar. Ateromatosis aórtica. Estenosis de la carótida interna derecha en su origen que se sugiere evaluar en forma dirigida con Ecografía Doppler.